TC de tórax
Hallazgos: Árbol traqueo bronquial principal permeable. Leve engrosamiento bronquial. Opacidad en banda retráctil de aspecto cicatricial en lóbulo superior derecho y lóbulo medio. Algunas opacidades peribronquiales superiores bilaterales y pequeños nódulos centrolobulillares sin cambios significativos. Ha aparecido una opacidad nodular peribronquial superior izquierda de 7 mm y otra en el segmento lateral del lóbulo medio que es 6 mm de contornos nodular parcialmente delimitados. No se observan focos de condensación ni derrame pleural. Otra opacidad nodular visible en lóbulo superior izquierdo sin variaciones significativas (imagen 86). Corazón de tamaño normal. Calcificaciones leves en la válvula aórtica y en vasos coronarios Grandes vasos mediastínicos de calibre conservado. Placas parietales calcificadas aórticas y en vasos supraaórticos. Diminución de tamaño de adenopatías mediastínicas, persistiendo adenopatía paratraqueal derecha de 11 mm. No se observan otras adenopatías. No se observan lesiones oseas traumáticas ni infiltrativas en esqueleto torácico. Hernia hiatal por deslizamiento.
Impresión diagnóstica: Bandas atelectásica cicatricial en lóbulo superior derecho y lóbulo medio, sin cambios Aparición de dos pequeñas opacidades nodulares, posiblemente inflamatorias. Ateromatosis aortocoronaria y de vasos supraaórticos. Pequeña hernia hiatal por deslizamiento.